Informe de TC de tórax

Descripción de hallazgos:
Examen técnicamente adecuado, con buena opacificación de la arteria pulmonar y sus ramas. No se observa defectos de llene en el árbol arterial pulmonar compatibles con trombos. Grandes vasos mediastínicos de trayecto y calibre normales. Tronco de la arteria pulmonar de 24 mm de diámetro. Placas de ateroma mixtas en el cayado aórtico. Cámaras cardiacas de tamaño conservado, con relación VD/VI < 1. No se observa derrame pericárdico. Prominencia de linfonodos subcarinales, para aórticos y suabaórticos, pero todos menores a 10 mm en su eje menor. Árbol traqueo-bronquial principal permeable. Pulmones hipoinsuflados. Áreas mal definidas en vidrio esmerilado y focos de condensación en lóbulo superior derecho y medio. Derrame pleural bilateral de moderada cuantía, mayor a derecha, asociado a atelectasia de ambos lóbulos inferiores. Quiste subpleural de 20 mm en el segmento anterior del lóbulo superior derecho. No se observa nódulos sospechosos mayores a 4 mm. Reservorio pectoral subcutáneo derecho con un catéter con extremo en vena cava superior. Esqueleto torácico sin lesiones traumáticas ni infiltrativas evidentes. Colecciones subcapsulares hepáticas, las mayores de 8 y 5 cms de longitud en el plano axial respectivamente.

Impresión:
Examen sin evidencias de tromboembolismo pulmonar. Áreas mal definidas en vidrio esmerilado y focos de condensación en lóbulos superior derecho y medio. Podrían estar en contexto de procesos inflamatorios - infecciosos. Correlacionar con antecedentes clínicos. Derrame pleural bilateral de moderada cuantía, asociado a atelectasia de ambos lóbulos inferiores. Resto del estudio sin cambios. Colecciones subcapsulares hepáticas, podrían corresponder a hematomas.